Hallazgos: Árbol traqueo bronquial principal permeable. No se observa imágenes de condensación. Pequeña opacidad nodular en el segmento anterior del lóbulo superior izquierdo de 3 mm (imagen 133, serie 1), sin cambios con respecto a estudio previo, de aspecto no agresivo. No se observa nódulos de carácter sospechoso ni nuevos nódulos pulmonares. Superficies pleurales y pericardio sin alteraciones. Corazón de tamaño normal. Grandes vasos mediastínicos de trayecto y calibre conservados. No se observa linfonodos mediastínicos aumentados de tamaño. Esqueleto torácico sin lesiones traumáticas ni infiltrativas evidentes. Pequeñas hernias de Bochdalek bilaterales, conteniendo tejido adiposo, similar a examen previo. Lesión focal hepática en el lóbulo derecho, con pequeño vasos periféricos, sin cambios con respecto a examen previo, puede corresponder a hemangioma.
Impresión: Examen sin cambios significativos.